Informe de TC de tórax

Hallazgos:
Examen técnicamente adecuado, con buena opacificación de la arteria pulmonar y sus ramas. No se observa defectos de llene en el árbol arterial pulmonar compatibles con trombos. Tronco de la arteria pulmonar de 28 mm de diámetro. Cámaras cardiacas de tamaño conservado, con relación VD/VI < 1. Pericardio sin alteraciones. Aumento del diámetro de las venas ácigos y hemiácigos, sin cambios. Vena cava superior permeable. No se observa linfonodos mediastínicos aumentados de tamaño. Pequeña adenopatía hiliar derecha de 10 mm. Árbol traqueo-bronquial principal permeable. No se identifica focos de condensación. Opacidades tenues parcheadas en vidrio esmerilado peribroncovasculares en los lóbulos inferiores, inespecíficas. Han aparecido 2 nódulos en vidrio esmerilado en los segmentos apical del lóbulo superior derecho de 5 mm y medial del lóbulo medio, de 8 mm. Bandas atelectásicas bibasales. No se observa derrame pleural. El resto sin cambios significativos.

Impresión:
Examen sin evidencias de tromboembolismo pulmonar. Aparición de nódulos en vidrio esmerilado en el pulmón derecho, que puede ser origen inflamatorio. Pequeña adenopatía hiliar derecha, inespecífica. Resto del estudio sin cambios significativos con respecto a estudio previo.